Informe de TC de tórax
Hallazgos: Vía aérea principal permeable, con secreciones traqueales y en bronquios fuentes. Engrosamiento difuso de las paredes bronquiales. Bronquiolectasias focales centrales en el segmento lateral del lóbulo medio. Enfisema pulmonar centrolobulillar confluente. No se observa focos de condensación ni nódulos de aspecto sospechoso. No se observa derrame pleural. Grandes vasos mediastínicos de calibre conservado. Corazón de tamaño normal, no se observa derrame pericárdico. No se identifica adenopatías. Sin lesiones óseas de carácter agresivo. Calcificaciones en el seno renal izquierdo, sin hidronefrosis.
Impresión: Enfisema pulmonar extenso. Nefrolitiasis izquierda no obstructiva.